TOMOGRAFÍA COMPUTADA DE TÓRAX
HALLAZGOS: Vía aérea principal permeable. Múltiples focos en vidrio esmerilado de predominio periferico y de mayor cuantia en lóbulos inferiores. Patrón reticular y bronquielectasias acompañando a las zonas en vidrio esmerilado. Sin derrame pleural ni neumotórax. Corazón de tamaño normal, no se identifica derrame pericárdico. Grandes vasos mediastínicos de calibre normal. No se identifican adenopatías mediastínicas.
IMPRESIÓN: Neumonía multifocal con patrón altamente sugerente de COVID-19 - patrón típico.